Hallazgos:
Tráquea y bronquios de calibre normal, permeables. Pequeños nódulos subpleurales de 2 mm en el segmento basal anteromedial del lóbulo inferior izquierdo (imagen 187) no visibles en examen previo. Otros pequeños nodulillos de 3 mm en el segmento basal anterior del lóbulo inferior derecho y basal posterior del lóbulo inferior izquierdo (imágenes 220 y 203), sin cambios. No se han agregado áreas de condensación. Reborde pleurales lisos. No se observa derrame. Corazón de tamaño y configuración normales. Arteria pulmonar de calibre normal. Aorta de calibre y trayecto normales, con placas de ateroma calcificadas en las paredes. Vena cava superior permeable. No se han agregado adenopatías en mediastino. Persiste dilatación esofágica. Anastomosis esófago - enteral sin variación. No se han agregado lesiones óseas. Cambios degenerativos de la columna dorsal. Pequeños nódulos hipodensos tiroideos bilaterales.

Impresión:
Pequeños nódulos pulmonares bilaterales de naturaleza indeterminada. Ateromatosis aórtica. Nódulos tiroideos.